Hallazgos:
Árbol traqueo-bronquial principal permeable. Divertículo traqueal. No se observa imágenes de condensación ni nódulos sospechosos. Densidad plana en el segmento apical del LSD de aspecto cicatricial (asociado a dilatación de estructuras bronquiales). Disminución de volumen del lóbulo inferior izquierdo, con algunas densidades lineales de aspecto residual. Patrón en mosaico, caracterizado por zonas de menor atenuación que se acentúa en la adquisición en espiración. Superficies pleurales y pericardio sin alteraciones. Corazón de tamaño normal. Grandes vasos mediastínicos de calibre y trayecto normales. Tronco de la arteria pulmonar mide 27 mm. Ateromatosis cálcica aórtica. No se observa linfonodos mediastínicos ni axilares aumentados de tamaño. Fractura de sexto arco costal posterior izquierdo, de aspecto secuelar. Resto de esqueleto torácico sin lesiones traumáticas ni infiltrativas evidentes.

Impresión:
Sin evidencias de enfermedad pulmonar fibrosante. Lesion de aspecto cicatricial en LSD. Signos de atrapamiento aéreo sugerente de enfermedad de la vía aérea pequeña. Ateromatosis cálcica aortica.